TC de tórax

Hallazgos:
Árbol traqueo bronquial principal permeable. No se observan imágenes de condensación ni nódulos sospechosos. Escaso retículo intralobulillar y vidrio esmerilado de predominio posterior bilateral, inespecífico. Superficies pleurales y pericardio sin alteraciones. Corazón de tamaño normal. No se observan adenopatías mediastínicas. Tiroides aumentada de tamaño a expensas de un nódulo izquierdo hipodenso de 33 x 27 x 56 mm, con extensión intratorácica, y que se ubica anterior a la tráquea, entre los vasos arteriales supra-aórticos y por sobre el cruce de la vena innominada. Lesión esclerótica en el arco anterior de la tercera costilla derecha, de aspecto no agresivo. Disminución difusa de la densidad hepática compatible con infiltración adiposa.

Impresión diagnóstica:
Nódulo tiroídeo con extensión intratorácica. Esteatosis hepática difusa.